Tomografía computada de tórax

Hallazgos:
Árbol tráqueo-bronquial principal permeable. Cambios postquirúrgicos en el pulmón derecho. No se observa focos de condensación. El nódulo sólido basal posterior del lóbulo inferior derecho, adyacente al plano de sutura, ha aumentado de tamaño, medía 7 mm y actualmente mide 15 mm (imagen 186). El nódulo sólido ápico-posterior del lóbulo superior izquierdo mide 3 mm (imagen 138) no presenta cambios. Nódulo calcificado en el segmento lateral del lóbulo inferior izquierdo de 3 mm (imagen 191), no presenta variaciones. No se observa derrame pleural. Corazón de tamaño normal. No se observa derrame pericárdico. No se identifica linfonodos mediastínicos ni hiliares aumentados de tamaño. Fractura antigua en el séptimo arco costal posterior derecho. Reservorio de quimioterapia pectoral derecho, con su extremo distal en vena cava superior.

Impresión:
Nódulo pulmonar basal derecho que ha aumentado significativamente de tamaño respecto a examen previo. Resto sin cambios significativos.